TC de tórax
Hallazgos: Árbol tráqueo-bronquial principal permeable. Grandes vasos mediastínicos de trayecto y calibre normales. Pulmones bien insuflados, sin imágenes de condensación. Tenues opacidades centrolobulillares bilaterales, distribuidos principalmente en los lóbulos superiores. Áreas de atenuación en mosaico en lóbulos inferiores. Nódulos pulmonares sólidos bilaterales menores de 4 mm. Algunos nódulos bilaterales adosados a la superficie pleural, el mayor de 6 mm en segmento basal lateral del lóbulo inferior derecho, compatibles con linfonodos intrapulmonares Nodulos pulmonares calcificados de aspecto benigno en el pulmón derecho. No se observa derrame pleural. No se observa linfonodos mediastínicos aumentados de tamaño. Linfonodos gastrohepáticos discretamente aumentados de tamaño. Corazón de tamaño normal. Pequeña hernia hiatal por deslizamiento. Imágenes hipodensas renales bilaterales, de hasta 12 mm a derecha, de aspecto quístico.
Impresión: Signos sugerentes de bronquiolitis respiratoria del fumador. Nódulos pulmonares bilaterales de naturaleza indeterminada. Linfonodos gastrohepáticos levemente aumentados de tamaño, inespecíficos. Pequeña hernia hiatal por deslizamiento. Probables quistes renales bilaterales.